Informe de TC de tórax
Antecedente clinico: Tumor renal derecho. Nefrectomía radical el 2007 Hallazgos Se compara con TAC previo del 05/12/2014. En el LSD ha crecido un nódulo sólido (imagen 55). Actualmente mide 12 mm de diámetro (media 7 mm). En el LID han aparecido tres nódulos sólidos de 10, 8 y 5 mm de diámetro (imagen 95) y ha aumentado de tamaño uno preexistente a 17 mm (medía 9 mm). Ha aumentado la extensión de un engrosamiento pleural nodular en el tercio medio del hemitórax derecho (imagen 64). Las restantes lesiones no presentan cambios significativos. Tráquea y bronquios principales permeables. Corazón de tamaño normal. Pericardio fino. No se observa linfonodos mediastínicos aumentados de tamaño No se observa derrame pleural.
Impresión: Aumento de tamaño y aparición de nuevos nódulos pulmonares. Aumento del engrosamiento pleural nodular